Tomografía computada de tórax
Hallazgos: Examen técnicamente adecuado, con buena opacificación de la arteria pulmonar y sus ramas principales. Las arterias lobares derechas se muestran amputadas a nivel del hilio pulmonar (antecedente quirúrgico). No se observan defectos de llene en el árbol arterial pulmonar izquierdo, que sugiera la presencia de trombos. Tronco de la arteria pulmonar de 28mm de diámetro. Cámaras cardiacas de tamaño conservado, con relación VD/VI < 1. Grandes vasos mediastínicos sin alteraciones. Pericardio sin hallazgos relevantes. No se observa linfonodos mediastínicos aumentados de tamaño. Ausencia de pulmón derecho y sus ramas bronquiales y vasculares, compatible con antecedente quirúrgico. Ocupando la cavidad torácica derecha se observa un gran hidroneumotórax. El componente líquido de éste, ocupa aproximadamente un 50% de la cavidad, identificándose en su interior áreas de mayor densidad y algunos septos, tabiques y burbujas aéreas. Se visualiza un cateter pig tail cuyo extremo distal de ubica en el aspecto más anterior del derrame pleural. Clips metálicos en los límites del lecho quirúrgico; basal posterior, lateral derecho, hilio y basal anterior. En ventana pulmonar el pulmón izquierdo se muestra parcialmente insuflado, observándose algunos lobulillos son densidad en vidrio esmerilado. Se aprecian bandas atelectásicas de predominio hacia las bases. No se observan imágenes de condensación ni nódulos. La pleura izquierda, en su aspecto más posterior y basal, presenta un engrosamiento irregular, de aspecto inespecífico. Árbol traqueo-bronquial izquierdo permeable. Catéter venoso central con extremo en vena cava superior. Esqueleto torácico sin lesiones relevantes.
Impresión diagnóstica: Examen sin evidencias de tromboembolismo pulmonar. Cambios postquirúrgicos de pleuroneumectomía derecha. Gran hidroneumotórax derecho ocupando el lecho quirúrgico. Engrosamiento irregular pleural izquierdo, de aspecto inespecífico. Bandas atelectásicas izquierdas.